Hallazgos: Arbol traqueobronquial principal permeable. No hay focos de condensación, presenta dos nódulos uno subpleural lingular que mide 4 mm calcificado y en el mismo segmento otro poligonal que mide 4,4 mm. Patrón de vidrio esmerilado centroacinar en lóbulo inferior izquierdo y escaso en el inferior derecho. Superficies pleurales y pericárdicas sin alteraciones Corazón de tamaño normal. Como variante anatómica se observa vena cava izquierda persistente, la que drena al seno coronario. No se observa vena cava superior derecha y el sistema ácigos drena al tronco braquiocefálico que llega hasta la vena vaca izquierda. La aorta ascendente mide 39 mm y descendente 27. Tronco de la arteria pulmonar 31 mm. Ateromatosis cálcica en aorta y arterias coronarias. Posible hernia hiatal En el cuerpo de la escápula derecha, en relación aspecto medial presenta exostosis de 16 mm ,con una matriz osificada , sin características de agresividad.
Impresión diagnóstica: Patrón vidrio esmerilado basal mayor a izquierda izquierda inespecífico, posiblemente inflamatorio. Ausencia de vena cava superior derecha. Vena cava izquierda persistente. Ateromatosis aórtica y coronaria. Pequeño osteocondroma del cuerpo de la escápula derecha